Informe de TC de tórax
Hallazgos: Examen limitado por artefacto de movimiento respiratorio y estudio en espiración. Adecuado contraste de la arteria pulmonar y ramas principales. No se observa defectos de llene sugerentes de trombos. Tronco de la arteria pulmonar de calibre normal. Corazón de tamaño conservado, con una relación VD-VI menor a uno. Leve derrame pericárdico. Aorta torácica de calibre conservado. Linfonodos axilares y supraclaviculares bilaterales levemente aumentados de tamaño. Diafragma ascendido. Vía aérea central permeable. Condensación y atelectasia parcial del lóbulo medio, língula y lóbulos inferiores. Derrame pleural laminar bilateral. No se observa neumotórax. Disminución difusa de la densidad hepática, compatible con infiltración grasa
Impresión: Examen sin evidencias de tromboembolismo pulmonar. Condensación y atelectasia parcial de lóbulo medio, língula y lóbulos inferiores. Derrame pleural laminar bilateral y leve derrame pericárdico. Linfonodos axilares y supraclaviculares levemente aumentados de tamaño.